Informe de TC de tórax

Hallazgos:
Árbol traqueo-bronquial principal permeable. Secreciones traqueales y algunas impactaciones mucosas de la vía aérea distal. Nódulo sólido redondeado bien delimitado periférico de 10 mm en el segmento basal posterior del lóbulo inferior izquierdo. (Medía 9 mm en 2015). Múltiples pequeños nódulos bilaterales mal definidos peribronquiolares menores a 5 mm, con leve predominio periférico y superior. Pequeño foco de relleno alveolar nodular periférico en el segmento basal anteromedial del lóbulo inferior izquierdo. No se observa derrame pleural. Finas bandas adherenciales pleurales basales izquierdas. Corazón de tamaño normal. Calcificaciones en arterias coronarias. Grandes vasos mediastínicos de calibre y trayecto habitual. Ateromatosis aórtica. No se observa linfonodos mediastínicos aumentado de tamaño. No se identifica lesiones óseas infiltrativas. Lesión ovalada con densidad grasa, que mide 33 x 20 mm en el espesor de la pared abdominal anterior, compatible con lesión de estirpe lipomatosa, sin cambios.

Impresión diagnóstica:
Nódulo sólido basal izquierdo, de leve mayor tamaño respecto al estudio del 2015. Múltiples pequeños nódulos bilaterales centrolobulillares, indeterminados, pudieran de origen inflamatorio de la vía aérea pequeña. Pequeño foco de relleno alveolar del lóbulo inferior izquierdo. Ateromatosis aortocoronaria.